TC de tórax

Hallazgos:
Tráquea y bronquios principales de calibre conservado, permeables. Pulmones bien insuflados. La imagen de bula del lobulo superior derecho, ha disminuido significativamente de tamaño, aunque persiste un nivel liquido en su interior y un pequeño foco de condensación del parénquima adyacente Se observa enfisema paraseptal e imágenes aéreas quísticas difusamente distribuidas, con predominio en la periferia, las de mayor tamaño en los ápices , En ambas bases y especialmente a derecha existen imágenes de bronquiolectasias y de retículo intralobulillar, asociadas a las imágenes de enfisema. Nodulo pulmonar periferico de 12 mm de diámetro en el segmento apicoposterior del lobulo superior izquierdo, adosado a la superficie pleural y de contorno irregular. No se observan linfonodos mediastínicos mayores de 10 mm. Silueta cardiaca de tamaño normal. Grandes vasos de calibre conservado, permeables. Calcificaciones parietales en el cayado aórtico.

Impresión:
Bula del lobulo superior derecho con signos sugerentes de sobreinfección, con importante regresion con respecto a examen previo. Enfisema paraseptal. Nodulo pulmonar del lobulo superior izquierdo de contorno irregular por lo que se sugiere controlar.